Tomografía computada de tórax

Hallazgos:
Derrame pleural bilateral moderado a extenso, mayor a derecha, con múltiples lóculos a ambos lados, presenta densidad líquida, no se identifica engrosamiento ni realce significativo de la pleura. Vía aérea principal permeable. Atelectasia parcial de lóbulo medio y lóbulos inferiores. No se observa focos de condensación ni neumotórax. Grandes vasos mediastínicos permeables y de calibre normal. Corazón de tamaño normal, sin derrame pericárdico significativo. No se identifican linfonodos mayores de 10 mm. Sonda enteral avanzada a abdomen. Muy pequeños nódulos hipodensos tiroideos. Catéter central derecho con extremo distal en vena braquiocefálica derecha. Sin lesiones óseas de carácter agresivo. Se han retirado los drenajes multipropósito pleurales bilaterales.

Impresión diagnóstica:
Moderado a extenso derrame pleural bilateral loculado, mayor a derecha.